Hallazgos: Vía aérea principal permeable. Tubo traqueal con extremo distal a 16 mm de la carina. Focos de condensación peribroncovasculares bilaterales en todos los lóbulos, mayores en lóbulos inferiores, asociados a vidrio esmerilado. Leve derrame pleural derecho y laminar izquierdo. Catéter yugular derecho con extremo distal en vena cava superior. Grandes vasos mediastínicos de calibre conservado. Corazón de tamaño normal, no se observa derrame pericárdico. Linfonodos mediastínicos normales. Sonda enteral avanzada a abdomen. Hidroneumoperitoneo moderado. Sin lesiones óseas de carácter agresivo. Fractura del segundo arco costal anterior derecho, con signos de consolidación en evolución. Extremo de catéter en vena cava inferior.
Impresión: Focos de condensación y vidrio esmerilado multifocales. Leve derrame pleural derecho y laminar izquierdo. Fractura costal derecha.